TC DE TÓRAX

DESCRIPCIÓN DE HALLAZGOS:
Arbol tráqueo-bronquial principal permeable. No se observa focos de condensación. No se observan nódulos pulmonares mayores de 4 mm. Imagen quística pulmonar de 6 mm en el lóbulo superior derecho, sin cambios. Leve engrosamiento pleural apical bilateral sin cambios. No se observa derrame pleural. Grandes vasos mediastínicos permeables, con placas de ateroma en aorta descendente. Saliente de perfil sacular en el aspecto ínfero-lateral del arco aórtico sin cambios respecto estudio previo. Corazón de tamaño normal. No se observan linfonodos mediastínicos ni hiliares mayores a 10 mm. Reservorio subcutáneo pectoral derecho con catéter con extremo distal en aurícula derecha. Esqueleto torácico sin lesiones destructivas. Espondilosis dorsal.

IMPRESIÓN:
Examen sin signos de diseminación secundaria y sin cambios.